Informe de TC de tórax
Antecedentes clínicos de esclerodermia en control. Hallazgos. Tráquea y bronquios de calibre normal, permeables. Banda atelectásica subsegmentaria en lóbulo inferior derecho. No hay evidencias de compromiso intersticial pulmonar por su enfermedad base. Pequeña hernia de Bochdalek posterolateral derecha de 25 mm. Nódulo solido de 6 mm en el segmento superior del lóbulo inferior derecho, adosado a la cisura, con broncograma aéreo. Corazón de tamaño y configuración normales. Pequeñas calcificaciones de arterias coronarias. Arteria pulmonar de 23 mm, de calibre normal. Aorta calibre y trayecto normales, con placas de ateroma calcificadas en el cayado. Tronco vasculares supraaórticos sin alteraciones. Adenopatía paracardíaca derecha , periesofágica y del ligamento gastrohepático de 13 mm. No se identifican otras adenopatías mediastínicas. No se identifican lesiones óseas. Glándula tiroides de volumen normal y contornos lobulados, con densidad heterogénea y alteración estructural difusa.
Impresión diagnóstica: Sin evidencias de enfermedad pulmonar intersticial. Nódulo pulmonar solido con broncograma aéreo. Se sugiere controlar Ateromatosis aortocoronaria. Adenopatías paracardíaca derecha, periesofágica y del ligamento gastrohepático. Alteración difusa glándula tiroides que se sugiere mejor evaluar dirigidamente mediante ecotomografía.